Informe de TC de tórax

Hallazgos:
Se logra adecuado contraste a nivel de arteria pulmonar y ramas segmentarias. Defectos de llene central en la arteria pulmonar izquierda, con extensión a las ramas segmentarias del segmento superior y anteromedial del LII, y segmento medial del lóbulo medio. Arteria pulmonar a nivel de la bifurcación aumentada de calibr, mide hasta 35 mm . Cámaras cardiacas aumentadas de tamaño, con leve desviación de septo y con relación VD/VI mayor a 1. Árbol tráqueo-bronquial principal permeable. Grandes vasos mediastínicos de trayecto y calibre normal. Ateromatosis cálcica de aorta torácica y arterias coronarias. Moderado derrame pleural bilateral, asociado a focos de condensación bibasales. Opacidades lineales en el segmento ápicoposterior del LSI y apical del LSD, asociado a bronquiectasias por tracción, de aspecto cicatricial. Moderado enfisema centrolobulillar y parasaeptal, de predominio en lóbulos superiores. Leve engrosamiento de septos interlobulillares. No se observa linfonodos mediastínicos aumentados de tamaño.

Impresión:
Tromboembolismo pulmonar en rama arteria pulmonar izquierda, con extensión a las ramas segmentarias del segmento superior y anteromedial del LII, y segmento medial del lóbulo medio, con signos de sobrecarga ventricular. Dilatación del tronco de la arteria pulmonar, que puede estar en el contexto de hipertensión pulmonar. Moderado derrame pleural bilateral, asociado a focos de condensación bibasales, con engrosamiento septal compatible con edema intersticial. Moderado enfisema centrolobulillar y parasaeptal. Opacidades lineales de aspecto cicatricial en ambos lóbulos superiores.